Tomografía computada de tórax
Descripción de hallazgos: Examen técnicamente adecuado, con buena opacificación de arterias pulmonares y sus ramas. No se observan defectos de llene en el árbol arterial pulmonar compatible con trombo. Tronco de la arteria pulmonar de 23 mm de diámetro. Grandes cámaras cardíacas de tamaño normal, con relación VD/VI < 1. Ateromatosis cálcica de arterias coronarias. Grandes vasos mediastínicos de trayecto y calibre normal. Calficaciones parietales aórticas y de troncos supra-aorticos. Dilatación de arterias bronquiales. No se observa derrame pleural. Pericardio sin alteraciones. No se observan linfonodos mediastínicos aumentados de tamaño. Árbol traqueo-bronquial permeable con engrosamiento de paredes bronquiales. Persisten múltiples bronquiectasias bilaterales, de similar cuantia respecto a estudio previo. Opacidades centrolobulillares asociadas a imágenes de árbol en bronte, bilaterales, de predominio de lóbulos inferiores que sugieres compromiso de la vía aérea pequeña con impactación mucosa. Atelectasias de aspecto cicatricial que predomina en lóbulos superiores, sin cambios significativos. Nódulos tiroideos bilaterales sin cambios significativos. Esqueleto óseo torácico sin lesiones traumáticas ni infiltrativas evidentes. En el segmento VIII hepático ha aparecido una lesión hipodensa que presenta realce periférico, nodular y discontínuo, que mide 22 mm. Lesión focal renal izquierda de 11 mm con densidad grasa, sin cambios.
Impresión: Examen sin evidencias actuales de tromboembolismo pulmonar. Bronquiectasias y atelectasias bilaterales de aspecto cicatriciales asociado a signos de enfermedad y obstrucción de la vía aérea distal con signos de impactación mucosa, sin variaciones significativas respecto a estudio previo. Ateromatosis cálcica aorto-coronaria. Lesión focal hepática. Lesión renal izquierda compatible con angiomiolipoma, sin cambios.